TC de tórax
Descripción de hallazgos: Árbol traqueo-bronquial principal permeable. Leve dilatación bronquial cilíndrica en lóbulo superior izquierdo, lóbulo medio y lóbulos inferiores. Nódulo sólido en segmento anterior del lóbulo superior derecho de 4 mm (imagen 62). Dos nódulos sólidos en la língula, uno de 10 mm (imagen 143) y otro de 4 mm (imagen 130) Opacidades reticulares y en vidrio esmerilado subpleurales, de predominio basal, asociado a algunas bronquiolectasias por tracción. No se observa panalización. Superficie pleural y pericardio sin alteraciones. Leve enfisema paraseptal y trazas de enfisema centrolobulillar. Corazón de tamaño normal. Calcificación del anillo mitral. Grandes vasos mediastínicos de trayecto y calibre normal. El tronco de la arteria pulmonar mide 25 mm. Ateromatosis aórtica. No observo linfonodos mediastínicos mayores a 10 mm. Lesión esclerótica, de bordes bien definidos de 7 mm en cuerpo vertebral de T12, pudiera corresponder a foco de enostosis. Esqueleto torácico sin lesiones traumáticas. Nódulos parcialmente calcificados en región mamaria izquierda.
Impresión diagnóstica: Enfermedad pulmonar difusa con algunos elementos de fibrosis, con patrón de posible UIP. Nódulos pulmonares bilaterales de naturaleza indeterminada. Leve enfisema pulmonar. Ateromatosis aórtica. Nódulos mamarios izquierdos.